TC de tórax

Hallazgos:
Árbol tráqueo-bronquial principal permeable. Condensaciones y atelectasias parciales en ambos lóbulos inferiores. Opacidades en vidrio esmerilado peribronquiales en los segmentos apical y posterior del lóbulo superior derecho. Atelectasias parciales en lóbulo medio y língula. Derrame pleural bilateral de leve cuantía, mayor a derecha, en donde se asocia a engrosamiento y realce pleural. Linfonodos mediastínicos prominentes, sin embargo miden menos de 10 mm en el eje menor. Corazón aumentado de tamaño. Prótesis valvular aórtica. Imagen sugerente de trombo en la orejuela izquierda. Derrame pericárdico. Electrodos de estimulación miocárdica. Grandes vasos mediastínicos de trayecto normal. Aumento del calibre de la válvula pulmonar, la que presenta un diámetro de 31 mm. Nódulo de 5 mm del lóbulo tiroideo izquierdo. Esternotomía con suturas metálicas continuas, sin signos de dehiscencia.

Impresión diagnóstica:
Derrame pleural bilateral de leve cuantía, mayor a derecha. Condensación y atelectasia en ambas bases pulmonares, a derecha con menor densidad segmentaria que puede estar en contexto de un proceso inflamatorio o un TEP previo. Focos de vidrio esmerilado del lóbulo superior derecho, de origen posiblemente inflamatorio. Cardiomegalia. Trombo en la orejuela izquierda. Derrame pericárdico de leve cuantía. Nódulo tiroideo izquierdo.